Descripción de hallazgos:
Árbol traqueo-bronquial principal permeable. No se observa focos de condensación. Nódulo sólido 3 mm en el segmento apical del lóbulo superior derecho, sin cambios. No han aparecido nuevos nódulos. Superficies pleurales y pericárdica sin alteraciones. Corazón de tamaño normal. Grandes vasos mediastínicos de calibre conservado. No se observan linfonodos mediastínicos mayores de 10 mm. En el esqueleto torácico no se observan lesiones traumáticas ni destructivas. Reservorio de quimioterapia en hemitórax izquierdo con extremo distal en vena cava superior.

Impresión:
Sin evidencia de diseminación torácica. Nódulo pulmonar de comportamiento benigno (sin cambios en período mayor a 2 años)